TC de tórax
Descripción de hallazgos: Examen limitado por artefactos de movimientos respiratorios. Pulmones hipoinsuflados. No se observan focos de condensación. Atelectasias de aspecto cicatricial de los segmento posterior del LSD, anterior y ápico-posterior del LSI, asociadas a bronquiectasias y calcificaciones, estas ultimas mayores a derecha. Opacidades reticulares tenues bilaterales, con imágenes quísticas en las regiones basales con aspecto de panal. paraseptal bilateral, este ultimo mayor hacia ambas bases pulmonares. Escasas imágenes de enfisema. No se observan nódulos pulmonares mayores de 3 mm. Corazón de tamaño normal. No se observa derrame pericárdico. Tronco de la arteria pulmonar de 32 mm. de diámetro. Calcificaciones parietales de aorta y sus ramas supraaórticas y coronarias. Catéter venoso central derecho con extremo distal en aurícula derecha. No se observan linfonodos mediastínicos aumentados de tamaño. Linfonodos hiliares y paratraqueales inferiores derechos calcificados. No se observa derrame pleural. Múltiples fracturas costales antiguas bilaterales.
Impresión: Atelectasia cicatricial asociada a bronquiectasias en ambos lóbulos superiores. Cambios fibrosos basales. Dilatación del tronco de la arteria pulmonar. Ateromatosis calcificada aorto-coronaria.